Hallazgos: Árbol traqueobronquial principal permeable. No se observan imágenes de condensación ni nódulos sospechosos. Superficie pleural y pericardio sin alteraciones. Grandes vasos mediastínicos de calibre trayecto normales. Corazón de tamaño normal. No se observan linfonodos mediastínicos ni hiliares aumentadas tamaño. No se observan lesiones óseas traumáticas ni destructivas. Reservorio quimioterapia en región pectoral derecha, con extremo distal en vena cava superior.
Impresión diagnóstica: Examen sin evidencia de diseminación en el torax.